TC de tórax

Hallazgos:
No se observan defectos de llene endovascular en árbol arterial pulmonar. Trronco de la arteria pulmonar de calibre en el límite normal superior (29 mm). Aorta de trayecto y calibre normales. Ateromatosis calcificada de aorta y coronarias. No se observan linfonodos mediastínicos aumentados de tamaño. Corazón de tamaño normal. Arbol traqueo- bronquial principal permeable. Pulmones adecuadamente insuflados, sin imágenes de condensación ni nódulos. Densidades reticulares de aspecto intersticial inespecificas en el lóbulo medio y lóbulo inferior derecho. Esqueleto torácico sin alteraciones.

Impresión:
Examen sin evidencias de tromboembolismo pulmonar. Ateromatosis aorto-coronaria.